Informe de TC de tórax

Hallazgos:
Tráquea y bronquios permeables y de calibre normal. Aumento de grosor del intersticio axial y periferico. No se observan focos de condensación. Grandes vasos de configuración y calibre normal. Placa de ateroma calcificado en el cayado aórtico. Corazón de tamaño normal, sin dilatación de cavidades. Existe discreto engrosamiento pericárdico, de menor grosor que en mayo de 2011. Se observan linfonodos paratraqueales derechos, a nivel de la carina, que miden hasta 11 mm en su diámetro menor.

Impresión diagnóstica:
Signos de congestión pulmonar. Examen sin evidencias de neumonia. Ateromatosis aórtica.